Hallazgos: Tráquea y árbol bronquial principal permeable. Disminución del volumen pulmonar derecho. No hay no se observan focos de condensación. Tenues opacidades reticulares en zonas dependientes del pulmón derecho, las cuales desaparecen con el prono. Atelectasia subsegmentaria del lóbulo inferior derecho. Se mantienen sin cambios significativos los nódulos del lóbulo inferior izquierdo. No se observa derrame pleural ni neumotórax. Cambios postquirúrgicos de esofagectomía, con mayor ascenso gástrico y de asas intestinales hacia el tórax, mayor en comparación con estudio previo. Corazón de tamaño normal. No se observa derrame pericárdico. Grandes vasos mediastínicos de calibre y trayecto conservados. El tronco de la arteria pulmonar mide 22 mm. Linfonodo subcarinal de 9 mm de diámetro su eje corto, similar a estudio previo. Leve espondilosis dorsal. No se observan lesiones óseas de aspecto agresivo.
Impresión diagnóstica: Cambios postquirúrgicos de esofagectomía con aumento del ascenso gástrico y de asas intestinales, en comparación con estudio previo. Nódulos pulmonares, de aspecto indeterminado, sin cambios significativos.